Hallazgos:
Vía aérea central permeable. Leve engrosamiento de las paredes bronquiales. No se observa focos de condensación. Pequeñas opacidades nodulares centrolobulillares periféricas en vidrio esmerilado, de predominio en lóbulos superiores. No se observa nódulos mayores de 5 mm. Trazas de enfisema centroacinar y leve paraseptal. No se observa derrame pleural ni pericárdico. Corazón de tamaño normal. Grandes vasos mediastínicos de trayecto y calibre normales. Placas de ateroma cálcicas marginales en el arco aórtico y origen de arteria subclavia izquierda. Adenopatía hiliar derecha de 9 mm. No se observa otras adenopatías. Tiroides aumentada de volumen a expensas de nódulos bilaterales, el mayor a izquierda, mide 43 x 34 mm, lo que determina leve disminución de calibre de la tráquea superior. Reservorio de quimioterapia en el espesor del tejido celular subcutáneo de la región pectoral derecha con extremo distal del catéter en vena cava superior. No se observa lesiones óseas traumáticas ni infiltrativas del esqueleto torácico. Espondilosis dorsal baja.

Impresión:
Estudio sin evidencia diseminación torácica. Hallazgos compatibles con bronquiolitis respiratoria y leve enfisema pulmonar, en contexto de paciente con hábito tabáquico. Pequeña adenopatía hiliar derecha, inespecífica. Ateromatosis aórtica. Bocio nodular.